Informe de TC de tórax
Descripción de hallazgos: Árbol tráqueo-bronquial principal permeable. Grandes vasos mediastínicos de trayecto y calibre normal. Pulmones bien insuflados, sin sombras de condensación. Se visualiza nódulo de 5 mm en el segmento lateral del lóbulo inferior derecho, otros de 8 y 2 mm en el segmento medial de lóbulo medio, otro de 2 mm en el segmento lateral del lóbulo medio y otros de 3 y 6 mm en el lateral del lóbulo inferior izquierdo No se observa derrame pleural. No se observa linfonodos mediastínicos aumentados de tamaño. Corazón de tamaño normal.
Impresión: Nódulos pulmonares de naturaleza indeterminada.